Informe de TC de tórax
Hallazgos: Árbol tráqueo bronquial principal permeable. Bronquiectasias cilíndricas en el lóbulo inferior izquierdo, segmentos basales. Pequeño foco de fibrosis aislado en el segmento basal anterior del lóbulo inferior izquierdo, caracterizado por opacidades reticulares y bronquiectasias por tracción sub cortical subpleurales. En el mediastino no se observa adenopatías, la aorta y la arteria pulmonar presentan calibre normal, hay algunas calcificaciones ateromatosas en el arco aórtico. El esófago torácico se observa moderadamente dilatado, sin aparente engrosamiento parietal, hay una hernia hiatal por deslizamiento. No observo derrame pleural ni pericárdico. Fractura costal consolidada, arco posterior inferior izquierdo.
Impresión diagnóstica: Bronquiectasias en lóbulo inferior izquierdo. Pequeño foco aislado de fibrosis periférica en este mismo nódulo. No observo adenopatías intra torácicas.